TC de tórax
Hallazgos: Árbol tráqueo-bronquial principal permeable. Pequeños nódulos perobronquiolares en el segmento apicoposterior en el lóbulo superior izquierdo. No se identifica imágenes de condensación. Nódulo de 4 mm en el segmento apical del lóbulo superior derecho (imagen 56). Nódulo subsólido del segmento lateral del lóbulo medio de 5 mm (imagen 124) Atelectasia lingular. Moderado derrame pleural izquierdo. Linfonodos paracardíacos derecho de 5 mm y en cadena mamaria interna derecha de 4 mm. Grandes vasos mediastínicos de trayecto y calibre normal. Placa calcificada marginal del arco aórtico. Corazón de tamaño normal. Laminar derrame pericárdico. Pequeña hernia de Bochdalek derecha con contenido adiposo. En ventana ósea no se identifica lesiones infiltrativas ni traumáticas. Pequeño nódulo tiroideo izquierdo hipodenso de 5 mm.
Impresión diagnóstica: Moderado derrame pleural izquierdo. Nódulos peribronquiolares en el lóbulo superior izquierdo que impresionan en contexto inflamatorio. Pequeños nódulos pulmonares derechos de naturaleza indeterminada. Laminar derrame pericárdico.